TC de tórax

Hallazgos:
No se cuenta con antecedentes clínicos en orden médica ni con exámenes previos. Hallazgos. Árbol traqueo - bronquial principal permeable. Engrosamiento de las paredes bronquiales. Engrosamiento pleuroparenquimatoso apical bilateral asociado a bronquiolectasias por tracción. Algunas opacidades nodulares irregulares en el lóbulo superior derecho, la de mayor tamaño subpleural mide 10 mm. Leve retículo periférico asociado a bronquiolectasias por tracción, mayor en el lóbulo medio y segmentos anteriores de lóbulos superiores. Imágenes aisladas de enfisema centrolobulillar. Superficie pleural y pericardio sin alteraciones. Corazón de tamaño normal. Calcificación de arterias coronarias. Grandes vasos mediastínicos de trayecto y calibre normales. Ateromatosis calcificada de aorta ascendente y descendente. No se observa linfonodos mediastínicos mayores de 10 mm. Linfonodo hiliar derecho de 7 mm. Esqueleto torácico sin lesiones traumáticas ni destructivas.

Impresión diagnóstica:
Opacidades pleuroparenquimatosas apicales bilaterales, que pueden ser de origen secuelar. Opacidades nodulares en el lóbulo superior derecho, de naturaleza indeterminada. Leves signos de enfermedad pulmonar intersticial, con elementos de fibrosis. Ateromatosis cálcica aorto- coronaria.